Tomografía computada de tórax

Hallazgos:
Árbol traqueo bronquial principal permeable. Parénquima pulmonar sin imágenes de condensación. Pequeños nódulos pulmonares menores de 3 mm en los segmentos posterior del lóbulo superior derecho, paracisural (imagen 66) y superior del lóbulo inferior izquierdo (imagen 83 ). Corazón de tamaño normal. No se observa derrame pericárdico. Grandes vasos mediastínicos son de trayecto y calibre normales. No se observa linfonodos mediastínicos aumentados de tamaño. No se observa derrame pleural. Esqueleto torácico sin lesiones destructivas.

Impresión:
Pequeños nódulos pulmonares bilaterales de naturaleza indeterminada.